Hallazgos: Vía aérea principal permeable. Marcado ascenso de la cúpula frénica derecha, concordante con parálisis diafragmática descrita en examen previo. No se observa focos de condensación ni nódulos de carácter sospechoso. Bandas atelectásicas basales izquierdas. Quiste aéreo subpleural en el segmento superior del lóbulo inferior derecho de 11 mm, inespecífico. Nódulos tiroideos bilaterales, el mayor heterogéneo a izquierda de 21 mm. Grandes vasos mediastínicos permeables, con placas de ateroma calcificadas parietales aórticas. Corazón de tamaño normal, no se observa derrame pericárdico. Calcificación en el anillo mitral y en arterias coronarias. No se identificaron adenopatías. Sin lesiones óseas de carácter agresivo.
Impresión: Ascenso diafragmático derecho, concordante con parálisis conocida. Ateromatosis aortocoronaria. Bocio nodular.